Hallazgos:
Tráquea y árbol bronquial principal permeables y de calibre normal. No se observan focos de condensación ni nódulos sospechosos mayores de 3mm. Superficie pleurales y pericardio sin alteraciones. Corazón de tamaño normal. Grandes vasos mediastínicos de calibre y trayecto conservados. El tronco de la arteria pulmonar de 23 mm. Linfonodos mediastínicos de tamaño y morfología normal. Leves cambios degenerativos de la columna dorsal. No se observan lesiones óseas agresivas en esqueleto torácico.

Impresión:
Examen sin hallazgos patológicos.